Hallazgos: Tráquea y bronquios principales permeables. Pulmones bien insuflados, no se observan imágenes de condensación. Nódulo pulmonar de 3 mm en segmento superior del lóbulo inferior derecho (imagen 67). Nódulos pulmonares calcificados de hasta 2 mm, benignos. Enfisema centrolobulillar aislado. Superficies pleurales y pericardio sin alteraciones. Corazón de tamaño normal. Calcificación de arterias coronarias y en válvula aórtica. Grandes vasos mediastínicos de trayecto normal. El tronco de la arteria pulmonar mide 22 mm y la aorta ascendente 41 mm. No se observan calcificaciones en la aorta ascendente. En este estudio sin medio de contraste las medidas aproximadas de la raíz aórtica son: Anillo: 23 mm sinusal 36 mm unión sino-tubular 31 mm. El arco aórtico mide 26 mm y la aorta descendente 24 mm. Ateromatosis calcificada de aorta y vasos supraórticos. Calcificación del ligamento pulmonar. No se observan linfonodos mediastínicos mayores de 10 mm. Esqueleto torácico sin lesiones traumáticas ni destructivas. Nódulo tiroideo derecho de 16 mm.
Impresión: Ectasia de la aorta ascendente. Ateromatosis coronaria, esclerosis cálcica de la válvula aórtica. Nódulo tiroideo derecho.